Tomografía computada de tórax
Descripción de hallazgos: Vía aérea principal permeable. Retículo subpleural bilateral homogéneo asociado a bronquiectasias cilíndricas en LM y bronquiolectasias por tracción, de predominio bibasal. No se observa panalización. Bandas atelectásicas basales bilaterales. Nódulo sólido de 4 mm (imagen 174) en segmento anterior del LSD. Leve enfisema paraseptal. No se observa imágenes de condensación. Pequeños nódulos calcificados bilaterales de hasta 3 mm, benignos. Superficies pleurales y pericardio sin alteraciones. Corazón de tamaño normal. Placas cálcicas en vasos coronarios. Grandes vasos mediastínicos de trayecto y calibre normal. Ateromatosis cálcica de cayado, aorta descendente y vasos supraaórticos. No se observa linfonodos mediastínicos ni axilares aumentados de tamaño. Esqueleto torácico sin lesiones traumáticas ni infiltrativas evidentes. Ascenso de hemidiafragma derecho. Pequeña hernia hiatal por deslizamiento.
Impresión diagnóstica: Enfermedad pulmonar intersticial difusa fibrosante, con patrón de posible UIP. Pequeño nódulo en LSD, inespecífico. Leve enfisema paraseptal. Ateromatosis aortocoronaria y de vasos supraaórticos. Hernia hiatal.